Descripción de hallazgos:
Árbol traqueo-bronquial principal permeable. No se observa imágenes de condensación. Los pequeños nódulos pulmonares en el segmento superior del LII y apicoposterior del LSI, no presentan cambios. No han aparecido nuevos nódulos pulmonares. La opacidad nodular paracisural izquierda sugerente de un linfonodo intrapulmonar, sin cambios. Osificaciones dendritiformes periféricas en segmentos basal anterior y posterior del LID, sin variaciones. Superficies pleurales y pericardio sin alteraciones. Corazón de tamaño normal. Calcificaciones en vasos coronarios. Grandes vasos mediastínicos de trayecto y calibre normales. Pequeñas placas calcificadas en arco aórtico. El tronco de la arteria pulmonar mide 25 mm. No se observa linfonodos mediastínicos aumentados de tamaño. Aparición de lesión ósea osteolítica con componente de partes blandas de aspecto agresivo en arco posterolateral de la 8° costilla derecha.

Impresión diagnóstica:
Aparición de lesión ósea de aspecto agresivo de la 8° costilla derecha, sugerente de implante secundario. Pequeños nódulos pulmonares izquierdos, de carácter indeterminado, sin cambios. Ateromatosis aortocoronaria.